Informe de TC de tórax
Hallazgos: Síndrome de distress respiratorio agudo. Se compara con tomografía del 12 de junio. Hallazgos. Vía aérea principal permeable, secreciones en el lumen del bronquio fuente derecho y de la tráquea. Tubo traqueal a 55 mm de la carina. Persiste derrame pleural bilateral moderado, a derecha con signos de loculación, de similar cuantía. Han disminuido los focos de condensación bilaterales, especialmente en el pulmón derecho, a este lado en los segmentos comprometido previamente predomina el vidrio esmerilado. Leve enfisema pulmonar paraseptal. Algunas bronquiectasias quísticas focales centrales en el lóbulo medio. Catéteres yugulares bilaterales con extremos en vena cava superior. Sonda enteral avanzada a abdomen. No se observa lesiones óseas de aspecto agresivo. Corazón y vasos del mediastino sin cambios.